HALLAZGOS: Se cuenta con Angiotc de junio de 2018 como referencia. Hallazgos. Tráquea y bronquios fuentes permeables, con algunas secreciones en el lumen de la tráquea. Engrosamiento bronquial difuso, de predomino en el lóbulo inferior derecho. Bronquiectasias cilíndricas difusas. Densidades nodulares centrolobulillares, algunas con morfología en "árbol en brote" en segmentos basales del lóbulo inferior derecho, se acompañan de pequeños focos de relleno alveolar y vidrio esmerilado. Estos hallazgos también están presentes en menor medida en el lóbulo medio. No se identifica nódulos de carácter sospechoso. Patrón de atenuación en mosaico pulmonar bilateral. No se observa derrame pleural. Dilatación del tronco de la arteria pulmonar, mide 42 mm. La aorta ascendente también está dilatada, mide 40 mm. Placas de ateroma calcificadas parietales aórticas. Corazón aumentado de tamaño, con dilatación del VI. Calcificaciones en el anillo mitral. Leve cantidad de líquido pericárdico. Linfonodos mediastínicos de tamaño normal, algunos tenuemente calcificados. No se observa lesiones óseas infiltrativas. Cambios degenerativos vertebrales multisegmentarios, con discreto acuñamiento dorsolumbar. Aumento de tamaño la glándula tiroides, especialmente del lóbulo izquierdo, con nódulos bilaterales. Quistes renales bilaterales.
IMPRESIÓN: Focos de condensación y signos de bronquiolitis infecciosa del lóbulo inferior derecho y, en menor medida, del lóbulo medio. Bronquiectasias bilaterales y signos de bronquiolitis constrictiva. Dilatación de arteria pulmonar, sugerente de hipertensión pulmonar. Dilatación de aorta ascendente. Ateromatosis aórtica. Cardiomegalia. Bocio nodular.